Antecedentes clínicos:
Poliglobullia. Obs neo oculto.

Descripción de hallazgos:
Tráquea y bronquios permeables. Escaso enfisema pulmonar apical. No se observan focos de condensación o nódulos mayores de 4 mm. Superficies pleurales sin engrosamientos o derrame. Aorta torácica y arteria pulmonar de calibre conservado. Corazón de tamaño normal. No se observan adenopatías hiliares o mediastínicas. Nódulo tiroideo izquierdo de 3,4 cm que se proyecta al mediastino. Estructura ósea sin lesiones destructivas o infiltrativas.

Impresión:
Examen sin hallazgos sugerentes enfermedad neoplásica en el tórax. Nódulo tiroideo izquierdo.